TC de tórax
ANTECEDENTES CLÍNICOS: Cáncer de colon. Se cuenta con tomografía de tórax del 10/02/2017 para comparar. HALLAGZOS: Árbol traqueo-bronquial principal permeable. No se observa imágenes de condensación. Pequeños nódulos pulmonares bilaterales sólidos, destacando en el segmento basal lateral del lóbulo inferior izquierdo un nódulo subpleural de 3 mm y otro de 4 mm (Imagen 239 y 242, respectivamente), sin cambios de tamaño. No han aparecido nuevos nódulos. Superficies pleurales y pericardio sin alteraciones. Corazón de tamaño normal. Grandes vasos mediastínicos de trayecto y calibre normales. No se observa linfonodos mediastínicos ni axilares aumentados de tamaño. Esqueleto torácico sin lesiones traumáticas ni infiltrativas evidentes. Reservorio de quimioterapia en región pectoral izquierda, con extremo distal en vena cava superior.
Impresión: Control de nódulos pulmonares, sin cambios respecto a estudio previo.